TC de tórax

Hallazgos:
Vía aérea principal permeable. No se observan focos de condensación. Nódulos pulmonares sólidos de 9 mm en segmento apicoposterior del lóbulo superior izquierdo (imagen 116) y basal anteromedial del lóbulo inferior izquierdo (imagen 180). Leve enfisema paraseptal y trazas de enfisema centroacinar. Superficies pleurales y pericardio sin alteraciones. Grandes vasos mediastínicos de calibre conservado. Ateromatosis aórtica y coronaria. Corazón de tamaño conservado. No se observan linfonodos mediastínicos aumentados de tamaño. Pequeño linfonodo retrocrural derecho de 6 mm, inespecífico. No se observan lesiones óseas destructivas en el esqueleto torácico.

Impresión:
Nódulos pulmonares izquierdos de naturaleza indeterminada. Ateromatosis aórtica y coronaria. Mínimo enfisema pulmonar.